TC DE TÓRAX
HALLAZGOS: Traquea y bronquios permeables, de calibre normal. Parénquima pulmonar sin focos de condensación ni nódulos sospechosos. Quistes enfisematosos aislados en el pulmón izquierdo. Superficies pleurales normales, sin derrame. Aorta torácica y arteria pulmonar de calibre conservado. Corazón de tamaño normal. No se observan adenopatías hiliares o mediastínicas. En la región paravertebral izquierda inferior se observa una de lesión de partes blandas alargada, de 20 x 10 mm en el eje axial, de contornos bien delimitados, que contacta con la superficie en ósea, sin signos de invasión. Esta lesión es homogénea con uso de contraste endovenoso. Nódulos tiroideos de hasta 16 mm. No se identifican lesiones óseas.
IMPRESIÓN: Nódulo fusiforme de partes blandas paravertebral izquierdo inespecífico que pudiera corresponder a una localización secundaria a su enfermedad de base.